Informe de TC de tórax
Hallazgos: Examen técnicamente adecuado, con buena opacificación de la arteria pulmonar y sus ramas. No se observan defectos de llene endovasculares en el árbol arterial pulmonar compatibles con trombos. Tronco de la arteria pulmonar de 29 mm de diámetro. Relación VD/VI < 1. Grandes vasos mediastínicos sin alteraciones. Linfonodos mediastínicos de tamaño normal. Corazón de tamaño normal. Superficies pleurales y pericardio sin alteraciones. Árbol traqueo-bronquial principal permeable. Pulmones adecuadamente insuflados, sin imágenes de condensación ni nódulos. Esqueleto torácico sin lesiones. Aorta abdominal y arterias iliacas comunes, iliacas internas e iliacas externas permeables y de calibre conservado, con múltiples placas de ateromas calcificadas aortoilíacas. Tronco celiaco y arteria mesentérica superior permeables, sin áreas de estenosis. Arteria mesentérica inferior permeable. Arterias renales permeables, de calibre conservado, sin áreas de estenosis. No se observan formaciones aneurismáticas. Eje porto-espleno-mesentérico y venas hepáticas permeables. Vena cava inferior y venas iliacas comunes, iliacas internas e iliacas externas permeables, de calibre y trayecto normales. Hígado de forma, tamaño y densidad normales. Pequeño quiste hepático, de 4 mm en el LHI. Vía biliar de calibre normal. Vesícula biliar distendida, de pared fina, con contenido homogéneo. Páncreas, bazo, riñones y glándulas suprarrenales de forma y tamaño normales. Quistes renales derechos menores de 5 mm y quistes parapiélicos bilaterales de hasta 23 mm. No se observa nefrolitiasis ni hidronefrosis. Vejiga distendida, de pared fina, con contenido homogéneo. No se observa útero ni masas anexiales. Estómago escasamente distendido, de pared no evaluable. Intestino delgado y colon de disposición y calibre normales. Divertículos en colon sigmoides, sin signos de complicación. No se observa líquido peritoneal ni linfonodos retroperitoneales mayores a 10 mm.
Impresión diagnóstica: Angio-TC de tórax -abdomen y pelvis sin hallazgos de carácter patológico. Quiste hepático simple. Quistes renales corticales derchos y parapiélicos bilaterales, Bosniak 1. Diverticulosis de colon, sin signos de complicación.